Descripción de hallazgos:
Examen técnicamente adecuado, con buena opacificación de la arteria pulmonar y sus ramas. No se observan defectos de llene en el árbol arterial pulmonar compatibles con trombos. Tronco de la arteria pulmonar dilatada, alcanza un diámetro de 37 mm. La rama derecha mide hasta 39 mm y la izquierda 31 mm. Las ramas segmentarias para los lóbulos inferiores también se observan aumentadas de calibre y de aspecto tortuoso. Restantes grandes vasos mediastínicos de calibre y trayecto conservados. Carótida común derecha tortuosa. Cámaras cardiacas aumentadas de tamaño, con relación VD/VI < 1. Signos de hipertrofia ventricular derecha. No se observan linfonodos mediastínicos aumentados de tamaño. Pericardio sin alteraciones. No se observa derrame pleural. Árbol traqueo-bronquial principal permeable. No se observan imágenes de condensación ni nódulos pulmonares sospechosos mayores de 5 mm. Ascenso del hemidiafragma derecho, con atelectasia del lóbulo medio y subsegmentarias basales derechas. Esqueleto torácico sin lesiones de aspecto agresivo.

Impresión:
Examen actual sin evidencias de tromboembolismo pulmonar. Dilatación de la arteria pulmonar y de sus ramas principales, compatibles con hipertensión pulmonar. Cardiomegalia. Signos de hipertrofia ventricular derecha. Atelectasias del lóbulo medio y subsegmentarias basales derechas.